Descripción de hallazgos:
Contraste adecuado de la arteria pulmonar y sus ramas, no se observaron trombos. Tronco de la arteria pulmonar de calibre normal, mide 26 mm. Corazón aumentado de tamaño por dilatación de las cámaras izquierdas. Adelgazamiento hipodenso septal y apical de la pared del VI. No se observa derrame pericárdico. Calcificaciones en arterias coronarias. Aorta permeable, con cambios quirúrgicos en aorta ascendente, arteria pulmonar y en vena cava inferior, concordantes con antecedente de trasplante cardíaco. El diámetro máximo de la aorta ascendente es de 43 mm, distal a la sutura. Placas de ateroma calcificadas parietales aórticas y en troncos supraaórticos. No se observa derrame pleural ni adenopatías. Pequeña hernia hiatal por deslizamiento. Aumento de tamaño de la glándula tiroides, con un nódulo hipodenso a izquierda. Vía aérea principal permeable. Focos de vidrio esmerilado parcheados bilaterales, en todos los lóbulos, de distribución peribroncovascular y periférica, con predominio medio superior, cuya extensión es menor del 70% en el parénquima pulmonar.. No se observa focos de condensación. Alambres de esternotomía continuos. Electrodos epicárdicos. Sin lesiones óseas de carácter agresivo.

Impresión diagnóstica:
Sin evidencias de tromboembolismo pulmonar. Dilatación de cámaras cardíacas izquierdas y secuela infarto septo apical del VI. Ateromatosis aortocoronaria. Neumonía multifocal con patrón altamente sugerente de Covid 19. Bocio nodular.